Hallazgos: No se observan defectos de llene en el árbol arterial pulmonar compatibles con trombos. Tronco de la arteria pulmonar de 29 mm de diámetro. Cámaras cardiacas de tamaño conservado. Grandes vasos mediastínicos sin alteraciones. Adenopatías subaórticas, hiliares y lobares bilaterales, la mayor hiliar izquierda de hasta 17mm de diámetro menor. Engrosamiento nodular pleural y pericárdico bilateral, mayor a izquierda. Moderado - severo derrame pleural izquierdo. Tráquea y bronquios principales permeables. Atelectasia de los segmentos basal posterior y lateral del lóbulo inferior izquierdo. Múltiples nódulos pulmonares sólidos bilaterales, el mayor de 42mm en el lóbulo inferior derecho. Esqueleto torácico sin lesiones traumáticas ni infiltrativas evidentes. Nódulos tiroideos hipodensos bilaterales de hasta 13mm a derecha.
Impresión: Examen sin evidencias de tromboembolismo pulmonar. Múltiples nódulos pulmonares sólidos bilaterales y engrosamiento nodular pleural y pericárdico, compatibles con implantes secundarios. Moderado derrame pleural izquierdo. Atelectasia de los segmentos basal posterior y lateral del lóbulo inferior izquierdo. Nódulos tiroideos bilaterales.